INFORME DE TC DE TÓRAX
DESCRIPCIÓN DE HALLAZGOS: Árbol traqueo bronquial principal permeable, con escasas secreciones traqueales. Leve enfisema en lóbulos superiores. No se identifican focos de condensación ni nódulos sospechosos. Nodulo de 4 mm en la cisura menor (imagen 80) sugerente de linfonodo pulmonar Discretas opacidades difusas parcheadas en vidrio esmerilado. Derrame pleural bilateral de leve a moderada cuantía mayor a derecha con atelectasias pasivas bibasales asociadas, sin realce de las hojas pleurales. Corazón de tamaño normal, pericardio sin alteraciones. Ateromatosis cálcica aorto coronarias. Tronco de la arteria pulmonar de calibre conservado mide 28 mm de diámetro. Grandes vasos mediastínicos de trayecto y calibre conservado. Linfonodo pericárdico de 6 mm de diámetro. No se observan otros linfonodos mediastínicos aumentados de tamaño. Acuñamiento de plataformas vertebrales superiores de T11 y L1. Secuela de fractura del arco posterior de la cuarta costilla izquierda. Esófago levemente distendido con contenido liquido en su interior. Quistes tiroideos izquierdos.
IMPRESIÓN: Enfisema pulmonar leve. Discreta opacidad en vidrio esmerilado, que podría ser hipo ventilatoria. Derrame pleural bilateral de mayor cuantía a derecha. Ateromatosis cálcica aorto coronaria. Acuñamiento de plataformas vertebrales de T11 y L1 según lo descrito. Secuela de fractura antigua costal izquierda.